Informe de TC de tórax

Descripción de hallazgos:
Árbol tráqueo-bronquial principal permeable. Grandes vasos mediastínicos de trayecto y calibre normal. Calcificación parietales de la aorta y coronaria izquierda. Pulmones bien insuflados con zonas de atenuación en mosaico, en forma bilateral, que se acentúan con en la adquisición en espiración. En las regiones subpleurales preferentemente a nivel de los lóbulos inferiores, se observa leve reticulación, sin observarse presencia de panal. En ápice derecho, se observa lesión cicatricial, asociada a bronquiectasias por tracción. Nódulos pulmonares calcificados bilaterales, de hasta 4 mm. No se observa derrame pleural. Linfonodos mediastínicos normales. Esófago de diámetro aumentado y paredes levemente engrosadas. Corazón de tamaño normal. Leve derrame pericárdico. Fractura parcial por aplastamiento de T11.

Impresión:
Áreas de mosaico compatibles con enfermedad de la vía aérea pequeña. Signos de leve enfermedad pulmonar intersticial, que puede estar en el contexto de su patología de base. Lesión cicatricial apical derecha con aspecto de secuela de TBC Ateromatosis cálcica aórtica y coronaria. Derreme pericardico leve.